Informe de TC de tórax
Hallazgos: Árbol tráqueo bronquial permeable. Se observa algunas bandas atelectásicas a nivel basal del lóbulo inferior derecho. Condensación global del lóbulo inferior izquierdo Moderada cantidad de derrame pleural, con bordes convexos, lo que sugiere encapsulamiento. Como variante anatómica se observa nacimiento de la arteria carótida común izquierda desde el tronco de la arteria braquio cefálica. Grandes vasos del mediastino de características conservadas. Cámaras cardíacas de amplitud normal. No se observan adenopatías mediastínicas ni hiliares. No se evidencia neumotórax.
Impresión diagnóstica: Condensación del lóbulo inferior izquierdo. Derrame pleural de moderada cuantía a izquierda. .